TC de tórax

Hallazgos:
Masas central hiliar izquierda de 4.7 x 3 cm que produce atelectasia completa del lóbulo superior izquierdo y engloba la arteria pulmonar izquierda y las venas pulmonares izquierdas y obstruye parcialmente el bronquio fuente del lóbulo inferior izquierdo. Múltiples nódulos (al menos 8) en el pulmón derecho con patrón de distribución bronquial., los mayores en el segmento anterior del lóbulo superior derecho de 13 mm y en el segmento basal posterior del LID de 12 mm. Grandes vasos mediastínicos de calibre y trayecto normal. Leve a moderado derrame pleural izquierdo. Múltiples adenopatías mediastínicas prevasculares, paratraqueales, subcarinales, hiliares bilaterales, cervicales bajas, supraclaviculares, retroperitoneales y retrocrurales. En ventana ósea se identifica una masa de partes blandas que produce lisis del esternón de 3.2 x 4.9 x 10 cm en los ejes antero posterior, transversal y longitudinal respectivamente. Corazón de tamaño normal. Leve derrame pericárdico. En cortes abdominales superiores se identifican imágenes de aspecto quísticas hepáticas y renal derecha. Glándulas suprarrenales sin alteraciones

Impresión diagnóstica:
Masa central hiliar izquierda de aspecto neoplásico, la cual produce obstrucción completa del lóbulo superior izquierdo y parcial del lóbulo inferior izquierdo, y engloba las venas pulmonares y la arteria pulmonar izquierda. Múltiples nódulos contralaterales con aspecto de compromiso secundario. Adenopatías mediastínicas, cervicales bajas, supraclaviculares, hiliares bilaterales, retrocrurales y retroperitoneales. Masa de partes blandas lítica esternal. Quiste hepáticos y renal derecho derecho.